Informe de TC de tórax

Hallazgos:
Árbol traqueo-bronquial principal permeable. Múltiples nódulos pulmonares bilaterales, de distribución aleatoria, el nódulo de mayor tamaño mide 17 mm, de aspecto lobulado ubicado en segmento apical del lóbulo inferior derecho (imagen 159), sin variaciones en tamaño respecto estudio previo. Algunos nódulos pulmonares han aumentado de tamaño, a modo de ejemplo nódulo en segmento basal posterior del lóbulo inferior derecho, mide 14 mm (antes medía 11 mm). Otros nódulos han aumentado entre 1-2 mm. No se observan focos de condensación. Leve enfisema paraseptal en los lóbulos superiores. Superficies pleurales y pericardio sin alteraciones. Corazón de tamaño normal. Grandes vasos mediastínicos de trayecto y calibre normales. Reservorio de quimioterapia la región pectoral derecha con extremo distal en vena cava superior. No se observan linfonodos mediastínicos mayores de 10 mm. Adenopatía paracardíaca de 8 mm. Esqueleto torácico sin lesiones traumáticas ni destructivas.

Impresión:
Nódulos pulmonares bilaterales compatibles con implantes secundarios, algunos de ellos han aumentado de tamaño respecto estudio previo. Leve enfisema pulmonar.